Informe de TC de tórax

Hallazgos:
Examen técnicamente adecuado, con buena opacificación de la arteria pulmonar y sus ramas. No se observan defectos de llene en el árbol arterial pulmonar compatibles con trombos. Tronco de la arteria pulmonar y aorta de calibre normal. Cámaras cardiacas de tamaño conservado, con relación VD/VI < 1. No se observa adenopatías mediastínicas ni hiliares. Superficies pleurales y pericardio sin alteraciones. Árbol traqueo-bronquial principal permeable. Atelectasias subsegmentarias en LSD, LM, língula y bibasales. No se observa imágenes de condensación ni nódulos sospechosos. Pequeña hernia diafragmática posterior izquierda, con contenido adiposo, sin signos de complicación. Esqueleto torácico sin lesiones traumáticas ni infiltrativas evidentes.

Impresión:
Examen sin evidencias de tromboembolismo pulmonar. Atelectasias subsegmentarias bilaterales. Pequeña hernia de Bochdalek izquierda, sin signos de complicación.